Hallazgos:
Vía aérea principal permeable. Persiste el extenso foco de condensación que compromete de forma parcial y predominantemente periférica el segmento anterior y posterior del lóbulo superior derecho y el segmento lateral del lóbulo medio. En el espesor de la condensación del segmento anterior del LSD se aprecia una imagen hipodensa peribronquial de 18 x 12 mm, puede corresponder a un área de necrosis. No se observan nódulos pulmonares mayores de 5 mm. No se identifica derrame pleural ni pericárdico. Grandes vasos mediastínicos de calibre conservado. Placas ateromatosas mixtas en aorta y troncos supraaórticos. Como variante anatómica la arteria vertebral izquierda nace del arco aórtico y es de aspecto hipoplásico. Menor contraste de algunas ramas segmentarias del lóbulo inferior izquierdo, que pudiera ser por artefacto de flujo. Corazón de tamaño normal. Pequeñas adenopatías hiliares derechas de hasta 12 mm. No se identifican otros linfonodos mediastínicos aumentados de tamaño. Esqueleto torácico sin lesiones óseas de aspecto agresivo. Hernia hiatal por deslizamiento.

Impresión:
Persiste el foco de condensación parcial del lóbulo superior derecho y lóbulo medio de aspecto inflamatorio infeccioso, con pequeña área hipodensa sugerente de necrosis, que se sugiere controlar. Adenopatías hiliares derechas, posiblemente reactivas. Ateromatosis mixta aórtica y de troncos supraaórticos. Hernia hiatal por deslizamiento.